Tomografía computada de tórax
Descripción de hallazgos: Tráquea y bronquios principales permeables y de calibre conservado. No se observan focos de condensación. En el segmento ápico posterior del lóbulo superior izquierdo se observa un nódulo tenue en vidrio esmerilado de 5 mm. Superficies pleurales normales. Dilatación de aorta ascendente. El diámetro máximo es de 4.2 cm. La aorta descendente mide 2.5. Gruesas calcificaciones en el anillo valvular aórtico. Raiz aortica impresiona de calibre normal, diámetro de 3,2 cm. en unión sinotubular. Calcificaciones finas del arco. Corazón de tamaño normal. No se observan linfonodos hiliares o mediastínicos aumentados de tamaño. Placas de ateroma parcialmente calcificadas en la aorta. Quiste renal izquierdo de 5.4 cm. Quiste en el lóbulo hepático izquierdo de 11 mm. Lesión focal de 8 mm en el segmento IV, de aspecto indeterminado con este método de estudio.
Impresión diagnóstica: Hallazgos compatibles con estenosis aórtica, dilatacion de aorta ascendente. Nódulo pulmonar izquierdo de aspecto tomográfico indeterminado. Quiste renal izquierdo. Quiste hepático. Lesión focal hepática de naturaleza indeterminada.